Informe de TC de tórax
Hallazgos: Árbol traqueo-bronquial principal permeable, con engrosamiento bronquial difuso bilateral. Leve dilatación bronquial cilíndrica en língula y lóbulo medio, con pequeñas densidades centrolobulillares. Bandas pleuroparenquimatosas apicales bilaterales. Masa en el segmento basal posterior del lóbulo inferior izquierdo mide de 32 x 17 mm, contacta la pleura y presenta un área de de menor densidad en su aspecto superior. Nódulo sólido de 8 mm en el segmento posterior de lóbulo superior derecho adyacente a un vaso y que impresiona provocar retracción del parénquima adyacente asociado a broncograma. Otro nódulo sólido de 5 mm en el segmento lateral del lóbulo medio (imagen 168). Foco de relleno alveolar en el segmento lateral del lóbulo medio adyacente a la cisura, con algunos nódulos centrolobulillares. Líquido pleural laminar basal izquierda. Corazón de tamaño normal. Superficie pericárdica sin alteraciones. Ateromatosis cálcica coronaria. Como variante anatómica arteria subclavia derecha aberrante. El resto de la de vasos mediastínicos de trayecto calibre conservado. Pequeñas placas de ateroma calcificadas en la aorta descendente y en origen de la arteria subclavia derecha. Múltiples adenopatías mediastínicas e hiliares formando conglomerados con centro hipodenso sugerente de contenido necrótico, la mayor de ellas de hasta 16 mm de ubicación subcarinal. determinan leve disminución de calibre de la rama derecha de la arteria pulmonar. Leve dilatación de arterias bronquiales. Fractura compresiva de dos cuerpos vertebrales dorsales. No se observan lesiones óseas destructivas. Bocio asociado múltiples nódulos bilaterales, el mayor de ellos derecha de 18 mm.
Impresión: Masa en el lóbulo inferior izquierdo de aspecto neoplásico. Nódulos sólidos en el pulmón derecho, indeterminados. Adenopatía mediastínicas e hiliares. Opacidad de relleno alveolar asociado a nódulos centrolobulillares en el lóbulo medio, de specto inflamatorio infeccioso. Ateromatosis aórtica y coronaria. Bocio nodular.